HALLAZGOS:
Árbol traqueo bronquial principal permeable. Nódulo solido 3mm en cara anterior de bronquio fuente izquierdo. Escasas imágenes de enfisema paraseptal. Nódulo solido de 4 mm en el vértice del lóbulo superior derecho. Nódulo solido de 4 mm en el segmento superior del lóbulo inferior derecho. Superficies pleurales sin alteraciones. No se observa derrame pleural. Grandes vasos mediastínicos sin alteraciones. Calcificaciones parietales aorticas. Corazón de tamaño normal. Pericardio sin alteraciones. Linfonodos mediastínicos de tamaño normal. Curvatura columna dorsal de convexidad a derecha. Espondilosis dorsal.

IMPRESIÓN DIAGNÓSTICA:
Nódulos pulmonares de naturaleza indeterminada. Escaso enfisema paraseptal. Pequeño nódulo parietal bronquio fuente izquierdo. Ateromatosis cálcica aórtica.